Informe de TC de tórax

Hallazgos:
Árbol traqueobronquial principal permeable. No se observan focos de condensación ni nódulos pulmonares sospechosos mayores de 3 mm. Superficies pleurales sin alteraciones. Grandes vasos mediastínicos de trayecto y calibre habituales. Corazón de tamaño normal, sin derrame pericárdico. No se observan linfonodos mediastínicos ni hiliares mayores a 10 mm. Tampoco identifico adenopatías en cadenas mamarias internas. Linfonodos axilares bilaterales, de morfología algo redondeada y aumentados levemente de tamaño, miden hasta 13 mm. Esqueleto torácico sin lesiones óseas de aspecto agresivo.

Impresión diagnóstica:
Adenopatías axilares bilaterales, inespecíficas.